Informe de TC de tórax
Hallazgos: Tráquea y bronquios principales permeables, sin lesiones luminales. Pulmones bien expandidos, sin imágenes de condensación ni nódulos. No hay derrame pleural ni pericárdico. Corazón y vasos del mediastino de calibre y trayecto normales. No hay adenopatías mediastínicas. No se observa engrosamiento parietales vasculares ni otros signos de vasculitis. Las imágenes del abdomen superior, muestran varias lesiones focales hepáticas compatibles con hemangiomas. Nódulo tiroideo izquierdo de 15 mm.
Impresión: Sin hallazgos toráxicos patológicos. Nódulo tiroideo izquierdo.